Informe de TC de tórax

Hallazgos:
Árbol tráqueo-bronquial principal permeable. No se observan focos de condensación ni nódulos pulmonares mayores de 4 mm. No se observa derrame pleural ni pericárdico. Corazón de tamaño normal. Grandes vasos mediastínicos de trayecto y calibre normal. No se identifican adenopatías mediastínicas. Esqueleto torácico sin lesiones óseas destructivas.

Impresión diagnóstica:
Examen sin evidencia de diseminación intratorácica.